TC DE TÓRAX
HALLAZGOS: Calcificación moderada de la válvula aórtica. Corazón moderadamente aumentado de tamaño con crecimiento de aurícula izquierda. Tronco de arteria pulmonar mide 25 mm. Aorta torácica de calibre homogéneo, con calcificación moderada del arco y segmento descendente. Adenopatías paratraqueales superiores e inferiores, subcarinales, en ambos hilios, en ambas axilas y en regiones supraclaviculares. La de mayor tamaño hasta 18 mm en la región axilar, no se demuestra abscesos nodales, ni confluencia de ellos. No se demostró derrame pleural ni derrame pericárdico. La tráquea y bronquios principales permeables, valoración del parénquima pulmonar limitada por adquisición en espiración y con movimiento respiratorio, en esta condiciones se identifica atelectasia subsegmentarias en ambos lóbulos inferiores. No se demostró nódulos o masas sospechosos.
IMPRESIÓN: Adenopatías multicompartimentales, sugieren cuadro linfoproliferativo. Cardiomegalia, crecimiento de aurícula izquierda.